Informe de TC de tórax

Descripción de hallazgos:
Árbol traqueo-bronquial principal permeable. No se identifican imágenes de condensación. Se observan nódulos pulmonares bilaterales (imágenes 58, 59, 60, 65, 77, 84, 97, 103 y 104), el mayor de 6mm en la língula, todos sin cambios de tamaño en comparación al examen previo. Leve enfisema centrolobulillar. Superficies pleurales y pericardio sin alteraciones. Corazón de tamaño normal. Grandes vasos mediastínicos de trayecto y calibre normales. Placas ateromatosas en el cayado aórtico, troncos supraaórticos y aorta descendente, algunas de ellas calcificadas. No se observan linfonodos mediastínicos mayores a 10 mm. Esqueleto torácico sin lesiones óseas destructivas.

Impresión:
Nódulos pulmonares sin variaciones de tamaño en comparación a examen previo. Leve enfisema pulmonar. Ateromatosis aórtica y de troncos supraaórticos.